TC de tórax

Descripción de hallazgos:
Tráquea y bronquios principales permeables. Tubo traqueal bien situado. Secreciones en tráquea y bronquios fuentes. Similar tamaño de las colecciones pleuromediastínicas posteriores, algunas con imágenes aéreas que van en disminución a derecha. Líquido y leve realce homogéneo parietal en el trayecto de la esofagectomía, en los tercios proximal y medio del mediastino, sin burbujas. Derrame pleural bilateral loculado, con engrosamiento y realce de las hojas pleurales, con leve aumento de tamaño de los lóculos del lóbulo superior izquierdo, los restantes de similar tamaño. Sendos drenajes de pleurostomía, sin cambios de posición ni acodaduras. Atelectasia parcial de los lóbulos inferiores. Han aparecido algunas opacidades de relleno alveolar y en vidrio esmerilado en el segmento lateral del lóbulo medio y en el segmento basal anterior del lóbulo inferior derecho, que puede ser de origen inflamatorio. Leve engrosamiento septal bilateral, mayor izquierda. Corazón y vasos del mediastino sin variaciones. Catéter venoso yugular derecho con extremo distal en vena cava superior. Linfonodos mediastínicos aumentados de tamaño, sin mayores cambios. Casi se ha resuelto completamente el enfisema de partes blandas de la pared torácica. Resto del examen sin nuevos hallazgos que consignar.